TC de tórax
Hallazgos: Densidades centrolobulillares en ambos lóbulos superiores, algunas con configuración en árbol en brote. No se observa focos de condensación. El árbol traqueo bronquial principal se observa permeable. Las estructuras vasculares mediastínicas no presentan alteraciones. No se observa linfonodos mediastínicos aumentados de tamaño. Cámaras cardíacas de tamaño normal. No se observa derrame pericárdico. Várices esofágicas
Impresión: Las imágenes descritas son compatibles con un cuadro infeccioso de la vía aérea pequeña.